Tomografía computada de tórax

Hallazgos:
Árbol traqueo-bronquial principal permeable. Pulmones adecuadamente insuflados. Opacidades pleuropulmonares periféricas en ambos lóbulos superiores. Se asocia a leve dilatación de estructuras bronquiales y opacidades focales de distribución bronquiocéntrica, algunas de morfología nodular. Tenue patrón de atenuación en mosaico en las bases pulmonares, con zonas de mayor transparencia asociadas a bronquios dilatados y de paredes engrosadas. Corazón de tamaño normal. Pericardio sin alteraciones. Grandes vasos mediastínicos de trayecto y calibre normales. Linfonodos mediastínicos discretamente aumentados de tamaño. Esqueleto torácico sin lesiones traumáticas ni infiltrativas evidentes.

Impresión diagnóstica:
Considerando el antecedente de transplante de médula ósea, las alteraciones descritas son compatibles con Fibroelastosis pleuropulmonar y cuadro infeccioso bronquiocéntrico ¿Aspergillosis broncopulmonar alérgica?. Signos sugerentes de bronquiolitis constrictiva en las bases pulmonares.